Informe de TC de tórax
Hallazgos: Artefacto de movimiento respiratorio. Vía aérea central permeable. Focos de vidrio esmerilado y relleno alveolar en el segmento posterior del lóbulo superior derecho y lingular inferior. Leve derrame pleural bilateral, asociado a atelectasia parcial de los lóbulos inferiores. No se observa neumotórax. Grandes vasos mediastínicos de trayecto y calibre conservados. Corazón aumentado de tamaño. Linfonodos mediastínicos de tamaño normal. Linfonodos hiliares izquierdos de hasta 9 mm.
Impresión diagnóstica: Leve derrame pleural bilateral y atelectasia pasiva adyacente. Los focos de vidrio esmerilado y relleno alveolar posiblemente corresponden a focos inflamatorios. Cardiomegalia.